Tomografía computada de tórax

Hallazgos:
Examen técnicamente adecuado, con buena opacificación de la arteria pulmonar y sus ramas. No se observa defectos de llene en el árbol arterial pulmonar compatibles con trombos. Tronco de la arteria pulmonar de y normal, mide 26 mm de diámetro. Cámaras cardiacas de tamaño conservado, con relación VD/VI < 1. Aorta torácica permeable y de calibre normal. No se observan linfonodos mediastínicos aumentados de tamaño. Superficies pleurales y pericardio sin alteraciones. Árbol traqueo-bronquial principal permeable. Pulmones sin imágenes de condensación ni nódulos sospechosos. Atelectasias subsegmentarias bibasales. Esqueleto torácico sin lesiones. Catéter central derecho con extremo distal en vena cava superior. Quiste renal izquierdo de 39 mm. Sobredistensión de la vesícula biliar.

Impresión:
Examen sin evidencias de tromboembolismo pulmonar. Quiste renal izquierdo.